INFORME DE TC DE TÓRAX

HALLAZGOS:
Cambios postquirúrgicos de esofagectomía con ascenso gástrico mediastínico retroesternal, con presencia de extravasación del medio contraste oral a nivel de la anastomosis en mediastino superior. Se identifica un trayecto fistuloso de dirección anterosuperior hasta la región supraesternal alcanzando el plano cutáneo en línea media. También se identifica un segundo trayecto fistuloso hacia el mediastino posterior en situación retrotraqueal, con extensión y vaciamiento hacia la cavidad pleural en la región apical derecha. Se asocia extenso derrame pleural derecho con signos de loculación, con bolsillos anterior de 6 cm, posterior de 2.4 cm, medial paramediastínico de 1.5 cm, cisural de 3.3 cm y subpulmonar de 2.6 cm. Bolsillo anterior y superior con presencia de burbujas y nivel hidroaéreo. Atelectasia casi completa del pulmón derecho. Moderado derrame pleural izquierdo, con atelectasia casi completa del lóbulo inferior izquierdo. Tubo pleurostomía derecho con extremo distal en cavidad pleural en situación basal medial, en relación al bolsillo posterior. Leve cantidad líquido pericárdico. Parénquima pulmonar visible sin imágenes de condensación ni nódulos sospechosos. Corazón de tamaño normal. Tronco de la arteria pulmonar de 31 mm, con relación AP /Ao mayor de 1,1. Restantes grandes vasos mediastínicos de calibre y trayecto conservados. No se identifican linfonodos mediastínicos mayores de 10 mm. Catéter venoso yugular derecho con extremo distal en vena cava superior. Sonda enteral cursando a través del estómago ascendido. Moderado enfisema partes blandas de la región cervical y en la pared torácica, mayor a derecha. No se identifican lesiones óseas de aspecto destructivo ni infiltrativo evidentes.

IMPRESIÓN:
Control de fístula esófago-gástrica, con trayectos fistulosos desde mediastino hacia el plano cutáneo cervical y a cavidad pleural derecha. Extenso derrame pleural multiloculado derecho atelectasia casi completa del pulmón derecho. Moderado derrame pleural izquierdo, con atelectasia inferior . Dilatación del tronco arteria pulmonar, que puede estar en contexto de hipertensión pulmonar.